Hallazgos:
Vía aérea principal permeable. Enfisema centroacinar y paraseptal bilateral, leve a moderado, de predominio en lóbulos superiores. En el LSD se observa un foco de atenuación en vidrio esmerilado de aproximadamente 27 mm asociado a una formación quistica con contenido aéreo de contorno irregular, que provoca retracción de la cisura. Finas bandas atelectásicas de predominio en ambos lóbulos inferiores. Nódulos sólidos de 8 y 9 mm de diámetro mayor en el segmento basal lateral del lóbulo inferior derecho y segmento basal lateral del LII (imágenes 228 , 221, 214 y 232 respectivamente), con aspecto de linfonodos intrapulmonares. Corazón de tamaño normal. Pericardio fino. Grandes vasos mediastínicos de calibre y trayecto conservados. Extensa ateromatosis aórtica parcialmente calcificada. No se identifican linfonodos mediastínicos aumentados de tamaño. Esqueleto torácico sin lesiones agresivas. Espondilosis y osteocondrosis dorsal. Nódulo calcificado de 7 mm en la mama izquierda.

Impresión:
Foco de atenuación en vidrio esmerilado en LSD. Por sus características morfológicas se sugiere controlar y si persiste, considerarla lesión sospechosa de neoplasia pulmonar primaria. Nódulos pulmonares bibasales sugerentes de linfonodos intrapulmonares. Enfisema pulmonar moderado. Ateromatosis aórtica.